DESCRIPCIÓN DE HALLAZGOS:
Árbol traqueo bronquial principal permeable. Se identifican múltiples bronquiectasias quisticas de predominio central en lóbulos superiores e inferior izquierdo. Algunos de ellas con nivel aire-líquido. Parénquima pulmonar con patrón de atenuación en mosaico de perfusión. Pequeños nódulos centrolobulillares, con morfología de árbol en brote en el lóbulo medio y segmento basal anteromedial izquierdo. No se identifican focos de condensación. Se identifican dos nódulos, uno en el lóbulo medio y otro en el segmento superior del lóbulo inferior derecho de 4 mm. Dilatación de arterias bronquiales en forma bilateral. Corazón de tamaño normal. Grandes vasos mediastínicos de trayecto y calibre normal. Linfonodo prominente paraaórtico ascendente. Aumento de densidad mal definido paraaórtico, que posiblemente corresponde a adenopatías. No se identifica lesiones óseas traumáticas ni destructivas. Nódulo de Schmorl en la plataforma superior de cuerpo vertebral de T11. Adenopatías cervicales inferiores bilaterales, de mayor tamaño izquierda. Nódulos subcutáneos bilaterales de hasta 12 mm

IMPRESIÓN:
Adenopatías mediastínicas superiores y periaórticas Numerosas bronquiectasias quísticas centrales bilaterales. Signos de bronquiolitis constrictiva bilateral. Pequeños nódulos centrolobulillares que corresponden a bronquiolitis infecciosa o impactación mucosa de la vía aérea distal. Pequeños nódulos pulmonares derecho naturaleza indeterminada.